TOMOGRAFÍA COMPUTADA DE TÓRAX
HALLAZGOS: Árbol tráqueo-bronquial principal permeable. Grandes vasos mediastínicos de trayecto y calibre normal. Leve derrame pleural izquierdo asociado a atelectasia segmentaria basal ipsilateral. En segmento apical de LSD se observa un nódulo de 3 mm y en segmento posterior de LSD un nódulo 3 mm calcificado. Numerosos linfonodos mediastínicos superiores, axilares bilaterales y cervicales levemente aumentados de tamaño. Adenopatía paracardiaca de 12 mm de diámetro menor. Derrame pleural derecho laminar. Corazón de tamaño normal. Leve derrame pericárdico. Adenopatías retroperitoneales.
IMPRESIÓN DIAGNÓSTICA: Derrame pleural izquierdo leve asociado a atelectasia basal segmentaria ipsilateral. Leve derrame pericárdico. Nódulo pulmonar derecho de naturaleza indeterminada. Adenopatías mediastínicas, axilares y cervicales. Se sugiere descartar un síndrome linfoproliferativo.